Hallazgos: Tráquea y bronquios permeables y de calibre normal. Engrosamiento de paredes bronquiales en las regiones centrales de ambos pulmones, lo que puede estar dado por cambios inflamatorios o edema intersticial. No se observan focos de condensación. Opacidades focales en vidrio esmerilado en el lóbulo medio y peribronquiales a izquierda inespecíficas. Pequeño nódulo de 3 mm en el segmento apical del lóbulo superior derecho. Nódulo de 3 mm en la língula. Opacidades basales bilaterales de aspecto hipoventilatorio. Superficies pleurales normales. Grandes vasos de configuración normal. Ateromatosis aórtica. Corazón aumentado de tamaño. Glándulas suprarrenales normales.
Impresión: Pequeños nódulos pulmonares derechos de aspecto tomográfico indeterminado. Ateromatosis aórtica. No se observan evidencias de neumonia.